Informe de TC de tórax

Descripción de hallazgos:
Vía aérea principal permeable. Leve engrosamiento difuso de paredes bronquiales. No se observa focos de condensación. Ha aparecido un nódulo sólido de 7 mm en el segmento basal lateral del lóbulo inferior izquierdo (imagen 179). Pequeño nódulo calcificado en el lóbulo superior derecho, benigno. No se observa derrame pleural. Grandes vasos mediastínicos de calibre conservado. Reservorio de quimioterapia pectoral derecho, con extremo distal de catéter en vena cava superior. Corazón de tamaño normal, no se observa derrame pericárdico. Calcificaciones coronarias. Adenopatía paracardíaca derecha de 9 mm, presente en imágenes previas aunque de tamaño no comparable. Esqueleto torácico sin lesiones infiltrativas.

Impresión:
Aparición de nódulo pulmonar en el lóbulo inferior izquierdo, sugerente de implante secundario. Adenopatía paracardíaca derecha.